TOMOGRAFÍA COMPUTADA DE TÓRAX
HALLAZGOS: En adquisición sin contraste se observa una imagen de semiluna espontáneamente densa en el aspecto posterolateral derecho de la aorta descendente, con punto de inicio inmediatamente posterior a la emergencia de la arteria subclavia izquierda, donde la aorta alcanza un diámetro máximo de 40 mm, extendiéndose hasta la aorta abdominal sin evidenciar su punto de término en este estudio. En fase contrastada se observa al menos cuatro puntos de reentrada desde el lumen hacia el hematoma a nivel de T4 en su porción proximal y a nivel de T8 y T9 en la más distal, que determinan el llenado parcial del espesor de este último por aproximadamente 94 mm de longitud (T4 a T9), compatible con disección aórtica en este segmento. Las arterias bronquiales e intercostales visibles impresionan depender del lumen verdadero a este nivel. Hacia distal la AMS Y tronco celíaco se observan permeables. Troncos supraaórticos sin alteraciones. Tronco de la arteria pulmonar mide 27 mm. Placas de ateroma mixtas en arco y aorta dscendente. Corazón de tamaño normal. Calcificaciones en válvulas mitral y aórtica y en arterias coronarias. No se observa derrame pericárdico. Se ha agregado leve derrame pleural bilateral. No se observa adenopatías mediastínicas. Vía aérea central permeable. Escasas secreciones traqueales. No se han agregado focos de condensación o vidrio esmerilado. Atelectasias subsegmentarias en bases y língula. Esqueleto torácico sin lesiones de aspecto agresivo. Secuelas de fracturas costales derechas y del cuerpo esternal. Fractura con acuñamiento anterior del cuerpo vertebral de T7, sin cambios.
IMPRESIÓN: Hematoma intramural Stanford B complicado con disección aórtica segmentaria, según lo descrito. Leve derrame pleural bilateral. Resto sin cambios.